TC de tórax

Hallazgos descritos previamente en contexto de síndrome venolobar congénito se presentan sin modificaciones. Cambios post quirúrgicos de lobectomía superior izquierda con una banda cicatricial en el límite entre el segmento superior del lóbulo inferior y en el segmento lingular. Elementos de sutura ubicados en la región mediastínica antero - lateral izquierda. No se observan nódulos pulmonares remanentes en este estudio de control, tampoco hay linfonodos mediastínicos aumentados de tamaño. Árbol traqueo bronquial principal permeable, no se identifican segmentos bronquiales apical posterior y anterior izquierdos, por cambios post quirúrgicos. Vasos mediastínicos de calibre y trayecto normal. Tronco de la arteria pulmonar de 25 mm, aorta ascendente de 33 mm y aorta descendente de 29 mm. Algunas calcificaciones de la pared de la arteria pulmonar, arteria aorta y arteria subclavia izquierda, sin cambios respecto al examen previo. Corazón en dextro - posición sin cambios. Enfisema pulmonar sin cambios. Atelectasia subsegmentaria basal inferior derecha.

Impresión:
Control post quirúrgico de lobectomía superior izquierda. No se observan nódulos pulmonares remanentes ni adenopatías en este estudio. Síndrome venolobar congénito. Ateromatosis cálcica del arco aórtico.